TC de tórax

Hallazgos:
Vía aérea principal permeable. Moderado derrame pleural bilateral, a derecha de leve mayor cuantía que en examen previo. Atelectasia de gran parte de los lóbulos inferiores y parcial del LSD. No se observa nódulos pulmonares sospechosos ni neumotórax. Grandes vasos mediastínicos permeables. La arteria pulmonar mide 30 mm. Aorta torácica elongada y tortuosa, dilatada en su porción descendente hasta 37 mm, presenta extensas placas de ateroma mixtas de predominio hipodenso, de superficie irregular. Ateromatosis de los troncos supraaórticos. Corazón de tamaño conservado. Calcificaciones coronarias y en plano valvular aórtico. No se observa derrame pericárdico. Linfonodos mediastínicos de tamaño normal. No se observa adenopatías axilares. Reservorio subcutáneo pectoral derecho con catéter con extremo distal insinuado en aurícula derecha. Acuñamiento de cuerpos vertebrales T3 y T6, presente en estudio previo.

Impresión:
Derrame pleural bilateral moderado, de leve mayor cuantía en examen previo. Resto sin cambios significativos.